TC de tórax

Antecedentes clínicos de enfisema. Hallazgos. Tráquea y bronquios de calibre normal. Secreciones traqueales. Engrosamiento de las paredes bronquiales bilateral. Impactaciones mucosas de la vía aérea periférica, especialmente en el lóbulo inferior izquierdo. Moderado enfisema centrolobulillar y leve paraseptal. Atelectasia parcial del lóbulo medio. Nódulo de 3 mm en segmento medial del lóbulo medio (imagen 187). No se identifica imágenes nodulares pulmonares de morfología sospechosa ni áreas de condensación. No hay evidencias de derrame pleural. Corazón de tamaño y configuración normal. Grandes vasos mediastínicos de calibre normal. Placas de ateroma calcificadas parietales en los troncos supraaórticos y en la aorta ascendente No se identifica adenopatías en mediastino. No se observa lesiones óseas destructivas.

Impresión:
Moderado enfisema pulmonar. Atelectasia parcial del lóbulo medio. Ateromatosis aórtica.